Informe de TC de tórax

Hallazgos:
Arbol traqueobronquial principal permeable. Ha aparecido un engrosamiento focal de la pared traqueal distal. Grandes vasos mediastínicos de calibre y trayecto conservados. Nueva opacidad focal de forma irregular de 13 mm, en el segmento anterior del LID, con el signo de halo reverso. No se identifican otros focos de condensación. No se observa derrame ni engrosamientos pleurales. No se identifica adenopatías mediastínicas. Corazón de tamaño normal. No se observan lesiones óseas traumáticas ni destructivas.

Impresión:
Pequeño foco de condensación en el LID. Engrosamiento focal de tráquea distal que no estaba presente en estudios previos.